DESCRIPCIÓN DE HALLAZGOS:
Árbol traqueo-bronquial principal permeable. Escasas secreciones traqueales y en bronquio principal derecho. Pulmones adecuadamente insuflados. No se identifican imágenes de condensación. El nódulo de 5 mm en el segmento superior del lóbulo inferior derecho se mantiene sin cambios (imagen 183). No han aparecido nuevos nódulos sospechosos. Finas bandas atelectásicas subsegmentarias bibasales. Superficies pleurales y pericardio sin alteraciones. Corazón de tamaño normal. Ateromatosis coronaria. Grandes vasos mediastínicos de trayecto y calibre normales. Algunas placas ateromatosas parcialmente calcificadas aórticas y en vasos supraaórticos. No se observan linfonodos mediastínicos aumentados de tamaño. Esqueleto torácico sin lesiones agresivas. Espondilosis y osteocondrosis dorsal.

IMPRESIÓN:
Estabilidad en el nódulo sólido pulmonar derecho. Ateromatosis aórtica y coronaria.